TC de tórax
Descripción de hallazgos: Arbol tráqueo bronquial principal permeable. En el segmento superior del LII, para cisural, se ha hecho evidente una lesión cavitada, que aparece comunicada a la vía aérea, es de paredes finas, se ven marginada por opacidad en vidrio esmerilado, mide aproximadamente 17 mm, y no era evidente en el estudio previo. Escasas opacidades en vidrio esmerilado centrolobulillares en LII. No se observa derrame pleural. Pericardio sin alteraciones. Corazón de tamaño levemente aumentado, aparente hipertrofia concéntrica del VI. Grandes vasos mediastínicos de calibre y trayecto conservado. No se observan linfonodos mediastínicos aumentados de tamaño. No se observa lesiones óseas destructivas en el esqueleto torácico.
Impresión: Lesión cavitada con halo en vidrio esmerilado en el LII, sugerente de infección por hongos en evolución.